TC de tórax

Hallazgos:
Árbol traqueobronquial permeable. Engrosamiento bronquial difuso de las paredes de la vía aérea central y periférica. Patrón de fibrosis pulmonar que se ha extendido en cuantía y distribución en comparación a control previo, caracterizado por panalización de predominio periférico y en las bases, con opacidades lineales, tenue vidrio esmerilado y bronquiectasias/bronquiolectasias por tracción. Opacidades nodulares previamente descritas en segmentos medial del lóbulo medio (imagen 85) y basal posterior del lóbulo inferior derecho (imagen 91) sin cambios. Otras dos opacidades en los segmentos medial del lóbulo medio y anterior del lóbulo superior derecho han aumentado de tamaño de 9 a 14 mm (imagen 79) y de 6 a 9 mm (imagen 65), respectivamente. Enfisema paraseptal bilateral. No se visualiza derrame pleural. Aumento del diámetro de la arteria pulmonar, de 31 mm actualmente. Calcificaciones parietales aórticas. No se aprecian adenopatías mediastínicas. Linfonodos paraaórticos y subaórticos calcificados. Corazón de tamaño conservado. Leve derrame pericárdico. Hernia hiatal por deslizamiento. Quistes renales bilaterales de hasta 53 mm a izquierda. No se observan lesiones óseas traumáticas ni destructivas en esqueleto torácico

Impresión:
Hallazgos compatibles con fibrosis pulmonar con patrón consistente con UIP, que ha aumentado respecto a TC previa. Opacidades nodulares pulmonares derechas, dos de mayor tamaño. Leve derrame pericárdico y algunos signos de hipertensión pulmonar. Ateromatosis aórtica. Hernia hiatal por deslizamiento.